Hallazgos:
Examen técnicamente adecuado, con buena opacificación de la arteria pulmonar y sus ramas. No se observa defectos de lleve sugerentes de trombos. Tronco de la arteria pulmonar mide 23 mm. Cámaras cardíacas de tamaño normal, con relación VD/VI <1. Grandes vasos mediastínicos de calibre normal. Origen común de arteria braquiocefálica derecha y carótida común izquierda, como variante. No se observa adenopatías mediastínicas. Superficies pleurales y pericardio sin alteraciones. Vía aérea central permeable. Condensaciones y opacidades parcheadas en vidrio esmerilado de distribución predominantemente periférica, que comprometen todos los lóbulos pulmonares, algo mayor a derecha. No se observa lesiones óseas destructivas.

Impresión:
Examen sin evidencia de tromboembolismo pulmonar. Hallazgos pulmonares altamente sugerentes de neumonía por COVID-19.